TC de tórax

Descripción de hallazgos:
Árbol tráqueo-bronquial principal permeable. Grandes vasos mediastínicos de trayecto y calibre normal. Pulmones regularmente insuflados. Infiltrados reticulares y engrosamientos interlobulillares de predominio subpleural, con gradiente apico - basal asociado en bronquiectasias de tracción y leve panalización en ambas bases pulmonares. El patrón de distribución es relativamente homogéneo en los distintos cortes. No se observan focos de condensación ni signos de atrapamiento aéreo. Leve enfisema paraseptal de predominio apical con algunas bulas en el ápice del pulmón izquierdo, la mayor de ellas de 15 mm. de diámetro mayor. No se observa derrame pleural. Linfonodos mediastínicos menores de 10 mm. de diámetro menor. Corazón de tamaño normal. El ventrículo derecho es prominente.

Impresión:
Enfermedad pulmonar intersticial asociada a colagenopatía que puede corresponder a una NSIP variedad fibrosa o una UIP. Enfisema pulmonar.